TC DE TÓRAX
HALLAZGOS: Bronquiectasias cilindrícas y varicosas en todos los lóbulos, con engrosamiento bronquial. Disminución de volumen del segmento anterior del LID , antero medial del LII y língula. Impactación mucosa y opacidades nodulares con morfología de árbol en brote en las regiones periféricas asociados a las bronquiectasias visibles, compatibles con bronquiolitis infecciosa. Foco de condensación periférica en el segmento posterior del LSD y en la língula. Nódulo de 5 mm en el segmento medial del LID sin cambios. Superficies pleurales normales. La aorta ascendente mide 30 mm y la descendente de 21 mm. El tronco de la arteria pulmonar principal mide 22 mm. Corazón de tamaño normal. Pericardio sin alteración. Linfonodos mediastínicos normales. Mastectomía derecha.
IMPRESIÓN: · Bronquiectasias bilaterales, sin cambios al comparar con estudio anterior. · Signos de bronquiolitis infecciosa. · Pequeño nódulo pulmonar derecho sin variaciones. · Mastectomía derecha.